Hallazgos: Cambios post quirúrgicos en mediastino superior (retiro de colon interpuesto). Defecto en la pared posterior de la traquea distal de aproximadamente 1 cm de longitud. Cambios post quirúrgicos de resección parcial del segmento medial del lóbulo medio. Condensación de ambos lóbulos inferiores. Derrame pleural bilateral con signos de loculación. Ambos han aumentado con respecto a examen previo. El drenaje pleural izquierdo no guarda relación con el derrame pleural y el derecho lo hace solo tangencialmente. Moderado neumotórax derecho y escaso neumotórax izquierdo, sin cambios significativos. Arbol bronquial principal permeable. Leve derrame pericárdico. Leve enfisema de partes blandas en hemitórax derecho y región cervical inferior, que ha disminuido en su extensión. Tubo endotraqueal bien posicionado con extremo distal aproximadamente a 56 mm de la carina. Catéter central derecho con extremo insinuado en la unión de la vena cava superior y la aurícula izquierda. Drenajes en mediastino posterior en ubicación paraaortica bilateral con extremo cefalico a nivel del bronquio intermedio
Impresión diagnóstica: Lesión de la pared posterior de la tráquea comunicada a mediastino. Derrame pleural bilateral loculado Cambios postquirurgicos en mediastino y lobulo medio